DESCRIPCIÓN DE HALLAZGOS: Vía aérea principal permeable. No se observan imágenes de condensación. Atelectasias subsegmentarias en lóbulo medio y lóbulos inferiores. No se observa derrame pleural ni neumotórax. Grandes vasos mediastínicos de trayecto y calibre normales. Corazón de tamaño normal. No se observan linfonodos hiliares ni mediastínicos mayores de 10 mm. Leve cantidad de tejido remanente tímico en mediastino anterior. Pequeña hernia hiatal por deslizamiento.
IMPRESIÓN DIAGNÓSTICA: Atelectasias subsegmentarias del lóbulo medio y lóbulos inferiores. Pequeña hernia hiatal por deslizamiento.